TOMOGRAFÍA COMPUTADA DE TÓRAX

DESCRIPCIÓN DE HALLAZGOS:
Vía aérea principal permeable. Pequeño traqueocele posterolateral derecho. No se observa imágenes de condensación. Algunos nódulos pulmonares bilaterales, el mayor de 4 mm en el segmento superior del lóbulo inferior derecho. Imagen quística de 5 mm en el segmento basal posterior del lóbulo inferior derecho. Engrosamiento pleural derecho nodular, especialmente con compromiso de la pleura mediastínica en el lóbulo inferior. Imágenes lineales densas pleurales derechas basales y en el lóbulo superior, que impresionan en relación con pleurodesis. Derrame pleural laminar izquierdo. No se observa neumotórax. Grandes vasos mediastínicos de calibre conservado. Corazón de tamaño normal. Linfonodos periesofágicos y retrocrurales derechos de hasta 5 mm.

IMPRESIÓN DIAGNÓSTICA:
Engrosamiento pleural nodular derecho de aspecto neoplásico. Cambios post pleurodesis y derrame pleural laminar a derecha. Pequeños nódulos pulmonares bilaterales de naturaleza indeterminada. Linfonodos periesofágicos y retrocrurales derechos levemente aumentados de tamaño.